Descripción de hallazgos:
Se obtiene contraste adecuado de la arteria pulmonar y sus ramas. El tronco de la arteria pulmonar se observa de calibre normal. No se observa defectos de llenado sugerente de trombo hasta ramas segmentarias. El árbol traqueobronquial principal se observa permeable. No se observa focos de condensación. En ambas bases y sectores corticales posteriores de los lóbulos inferiores se observa opacidades periféricas que posiblemente corresponden a fenómenos hipoventilatorios. Cámaras cardiacas de tamaño normal. No se observa derrame pericárdico. Abundantes placas ateromatosas calcificadas en las paredes aórticas. No observo linfonodos mediastínicos aumentados de tamaño.

Impresión:
Examen negativo para tromboembolismo pulmonar.